TC de tórax
Hallazgos: Árbol traqueobronquial principal permeable. No observo focos de condensación ni nódulos pulmonares de aspecto sospechosos. Superficies regulares y pericardio sin alteración. Corazón de tamaño normal. Grandes vasos mediastínicos de trayectos y calibre normal. En tronco vena arteria pulmonar mide 19 mm. No observo linfonodos mediastínicos mayores a 10mm. Esqueleto torácico sin lesiones traumáticas ni destructivas. Nódulo tiroideo derecho hipodenso que mide 7mm.
Impresión: Examen sin hallazgos patológicos.